TOMOGRAFÍA COMPUTADA DE TÓRAX
DESCRIPCIÓN DE HALLAZGOS: Árbol traqueo-bronquial principal permeable. Pulmones poco insuflados, no observo enfisema significativo ni signos de enfermedad pulmonar intersticial. Severo derrame pleural multiloculado izquierdo asociado a engrosamiento pleural difuso que realza tras la administración de medio de contraste. Leve derrame pleural derecho sin signos de encapsulamiento. Atelectasia pasiva lobar completa del LII. Atelectasia pasiva lobar parcial que compromete los segmentos basales del LID. En el espesor del parénquima pulmonar comprimido de los segmentos basales izquierdos se aprecia una colección hidroaérea, redondeada, de 16 mm de diámetro, bien definida, que contacta la pleura visceral. En el parénquima atelectásico derecho se aprecian varias zonas tumefacta de baja densidad, una de ellas con escaso contenido aéreo. Opacidades en vidrio esmerilado en el lóbulo superior izquierdo, que inclusive puede corresponder a fenómenos hipo ventilatorios. Grandes vasos mediastínicos de trayecto y calibre normales. Adenopatía hiliar derecha, retrocrural izquierda y paraesofágica izquierda, inespecíficas. Esqueleto torácico sin lesiones líticas. Fracturas costales de aspecto subagudo en el arco anterolateral de ambas 9nas costillas y la 8va izquierda. Disminución de altura y esclerosis del cuerpo vertebral T8.
IMPRESIÓN: Empiema izquierdo. Leve derrame pleural derecho. Opacidades nodulares en ambos lóbulos inferiores, algunas de ellas cavitarias y contactando la pleura, sugerente de abscesos. Adenopatías mediastínicas inespecíficas. Fracturas costales y fractura flexo compresiva de vértebra dorsal, no recientes.